Tomografía computada de tórax
Hallazgos: Artefacto de movimiento respiratorio, que limita la evaluación de las bases pulmonares. Vía aérea central principal permeable. Dilatación bronquial en segmentos basales de lóbulos inferiores y língula inferior. Extensas áreas de opacidad en vidrio esmerilado peribroncovasculares y periféricas en todos los lóbulos pulmonares asociadas a engrosamiento liso de los septos. Hacia el aspecto posterior de ambos campos pulmonares también se aprecian imágenes de condensación, siendo mayores hacia ambos lóbulos inferiores. Corazón aumentado de tamaño. Pericardio fino, sin derrame significativo. Algunas calcificaciones en vasos coronarios. Aorta torácica de calibre conservado, con finas placas parietales calcificadas en el arco. Tronco de la arteria pulmonar de 32 mm. Linfonodos mediastínicos menores de 10 mm. Esqueleto torácico sin lesiones agresivas evidentes. Cambios degenerativos en columna, algo mayores en vértebras cervicales bajas. En segmentos visibles del abdomen se identifica un pequeño cálculo renal izquierdo de 3 mm y contenido de densidad cálcica en el cístico que puede corresponder a litiasis vesicular.
Impresión diagnóstica: Hallazgos tomográficos sugerentes de neumonía COVID 19. Considerar menos probablemente congestión pulmonar como diagnóstico diferencial o sobreagregado. Cardiomegalia. Ateromatosis aórtica y coronaria. Bronquiectasias bilaterales. Leve dilatación del tronco de la arteria pulmonar. Nefrolitiasis izquierda y colecistolitiasis.